Informe de TC de tórax
Hallazgos: Arbol tráqueo bronquial principal permeable. No se observan focos de condensación ni signos de enfermedad intersticial. No se observan nódulos mayores de 3 mm. Superficies pleurales y pericárdicas sin alteraciones. Corazon de tamaño normal. Grandes vasos mediastínicos de tamaño y trayecto conservado. La arteria aorta ascendente mide 36 mm., descendente, 25 mm y el tronco arteria pulmonar 28 mm. Pequeña placa calcificada en aorta descendente. Linfonodo paraaortico de 6 mm calcificado. Linfonodos paracardiacos aumentados de tamaño de hasta 9 mm. Linfonodo paraesofágico inferior aumentado de tamaño. Linfonodos axilares prominentes. Todos estos estaban presentes de similar tamaño en estudio anterior y no presentas cambios. Espondilosis dorsal. Cálculos en el tercio medio del riñón derecho el mayor de 4 mm de diámetro mayor, no obstructivo. Linfonodos abdominales superiores levemente aumentados de tamaño.
Impresión: No se observan signos de enfermedad pulmonar intersticial. Ateromatosis aórtica Nefrolitiasis derecha no obstructiva